Tomografía computada de tórax

Hallazgos:
Árbol tráqueo-bronquial principal permeable. Grandes vasos mediastínicos de trayecto y calibre normal. Calcificaciones parietales en aorta en su porción ascendente, descendente y en su arco. Calibre de tronco pulmonar de 25mm. Patrón reticular intralobulillar asociado a bronquioloectasias por tracción, con aéreas de vidrio esmerilado aislado y nódulos centrolobulillares en lóbulos superiores. Este compromiso si bien es de predominio periférico y basal, ´tambien muestra compromiso importante de los lobulos superiores y distribucion central peribroncovascular en algunas zonas. No se observa derrame pleural. Adenopatías mediastínicas sub aorticos, subcarinales y paratraqueales inferiores, la de mayor tamaño es de 1,4 cm Corazón de tamaño normal. Esófago torácico dilatado.

Impresión:
Signos tomográficos de enfermedad pulmonar difusa de tipo fibrótica,. Por el compromiso de los lobulos superioes y la distribución central en algunas zonas, esto puede corresponder a una alveolitis extrínseca crónica. Adenopatías mediastínicas. Esófago torácico dilatado. Ateromatosis cálcica aórtica.